TC de tórax
Hallazgos: Árbol traqueo-bronquial principal permeable. Pulmones hipoinsuflados. Condensación del segmento medial del lóbulo con aparente trayecto fistuloso a diafragmático ipsilateral que se comunica hacia el espacio perihepático y se asocia a extensa colección subfrénica y subhepática. No se aprecian nódulos. Finas bandas atelectásicas subsegmentarias basales derechas. Superficies pleurales y pericardio sin alteraciones. Leve cardiomegalia. Aorta de calibre normal, con ateromatosis del cayado aórtico. Resto de los grandes vasos mediastínicos de trayecto y calibre normales. Adenopatía subcarinal de 10 mm en su eje menor. No se observan otros linfonodos mediastínicos aumentados de tamaño. Esqueleto torácico sin lesiones.
Impresión diagnóstica: Condensación del lóbulo medio asociada a aparente trayecto fistuloso diafragmático y colecciones perihepáticas de posible etiología inflamatoria - infecciosa. Atelectasias subsegmentarias basales derechas. Ateromatosis aórtica. Adenopatía mediastínica.